Hallazgos: Examen técnicamente adecuado, con buena opacificación de la arteria pulmonar y sus ramas. No se observan defectos de llene en el árbol arterial pulmonar compatibles con trombos. Tronco de la arteria pulmonar mide 29 mm de diámetro. Cámaras cardiacas de tamaño conservado, con relación VD/VI < 1. Grandes vasos mediastínicos sin alteraciones. No se observan linfonodos mediastínicos aumentados de tamaño. Leve derrame pericárdico. Superficies pleurales sin alteraciones. Vía aérea principal permeable. Atelectasias subsegmentarias bibasales. Pequeño foco de relleno alveolar en el segmento basal anterior derecho. No se identifican nódulos pulmonares mayores de 4 mm. Persisten sin cambios significativos las múltiples lesiones óseas líticas del esqueleto torácico y las fracturas por aplastamiento descritas en exámenes previos. Pequeños nódulos mamarios izquierdos calcificados de hasta 7 mm.
Impresión: Examen sin evidencias de tromboembolismo pulmonar. Leve derrame pericárdico. Pequeño foco de relleno alveolar basal derecho. Atelectasias subsegmentarias bibasales. Resto del estudio sin variaciones significativas.